TC de tórax
Hallazgos: Tráquea y bronquios principales permeables. Secreciones en bronquios subsegmentarios. Pulmones sin focos de condensación. Leve enfisema paraseptal y centrolobulillar. Opacidad nodular pulmonar alargada subpleural de 8 mm en el segmento basal posterior del lóbulo inferior derecho (imagen 231). Otros nódulos pulmonares bilaterales, todos menores de 4 mm, la mayoría impresiona dentro del lumen bronquiolar. Pleura y pericardio sin alteraciones. Corazón de tamaño normal. Grandes vasos mediastínicos de calibre y trayecto normales. Ateromatosis aórtica cálcica. Linfonodos mediastínicos e hiliares menores a 10 mm en su eje menor. No se observa lesiones óseas traumáticas ni destructivas. Nódulo tiroideo izquierdo de 15 mm, parcialmente calcificado. Pequeña hernia hiatal por deslizamiento.
Impresión: Enfisema pulmonar. Opacidad nodular pulmonar del lóbulo inferior derecho de naturaleza indeterminada. Pequeños nódulos pulmonares bilaterales, posiblemente correspondan a impactaciones mucosas. Ateromatosis aórtica. Nódulo tiroideo izquierdo.